Hallazgos: Grandes vasos mediastínicos de trayecto y calibre normal. Corazón de tamaño normal. Linfonodos mediastínicos pretraqueales de hasta 18 mm Árbol tráqueo-bronquial principal permeable. Pulmones bien insuflados, de arquitectura conservada. Se observan tenues opacidades en vidrio esmerilado bilaterales perihiliares, asociada a leve engrosamiento septal y derrame pleural bilateral, moderado a derecha y leve a izquierda. Pequeño nódulo de 4 mm en lóbulo medio.
Impresión: Los hallazgos descritos en el parénquima pulmonar pudiesen estar en el contexto de un proceso inflamatorio-infeccioso. Hay que considerar como diagnóstico diferencial congestión pulmonar. Derrame pleural bilateral.